Informe de TC de tórax
Hallazgos: Árbol traqueobronquial principal permeable. Condensación parcial del LII que compromete los segmentos basales anteromedial, lateral y posterior, con leve disminución de volumen de éste. Presenta broncograma sin una masa en el espesor del parénquima. No se observan signos de necrosis pulmonar. La condensación contacta ampliamente con la superficie pleural y no se observan signos sugerentes de compromiso de la pared torácica. En la base derecha se observa un leve aumento atenuación en vidrio esmerilado en una pequeña condensación basal posterior. También se observa escaso vidrio esmerilado y pequeña de relleno alveolar en el lóbulo medio. No se aprecia nódulos sospechosos. Algunos nódulos pequeños menores de 4 mm de aspecto benigno. No se parecía derrame pleural. El VI levemente aumentado de tamaño. Pericardio sin alteraciones. Grandes vasos mediastínicos de trayecto y calibre normales. En el territorio vascular pulmonar no se observan defectos de llene que sugieran trombos. Linfonodos hiliares izquierdos y su aórticos levemente aumentados de tamaño. No se aprecia lesiones óseas traumáticas ni destructivas.
Impresión diagnóstica: Extensa condensación en el LII con leve componente atelectásico y pequeños focos de condensación en el pulmón derecho. No se observan hallazgos sugerentes de enfermedad neoplásica. Se sugiere controlar hasta resolución.